TC de tórax
Descripción de hallazgos: Tráquea y grandes bronquios permeables. Estudio limitado por artefacto de movimiento respiratorio, en estas condiciones no se reconoce foco de consolidación del parénquima pulmonar, solo opacidad hipo ventilatoria basal posterior bilateral. No observo derrame pleural. Corazón aumentado de tamaño. Aorta torácica presenta dilatación del segmento ascendente, donde alcanza 50 mm. Moderado ateroma del arco aórtico y segmento descendente de la aorta torácica. Calcificación severa de arterias coronarias. No observo adenopatías mediastínicas. Sonda por esófago torácico extremo distal a nivel gástrico.
Impresión: Ateromatosis aórtica, aneurisma de aorta ascendente. Ateromatosis cálcica de arterias coronarias.